Descripción de hallazgos:
Tráquea y bronquios principales permeables. Estructuras vasculares mediastínicas de trayecto y calibre normales. No se observa linfonodos mediastínicos aumentados de tamaño. Corazón de tamaño normal. Pericardio fino. Bandas atelectásicas subsegmentarias en lóbulos inferiores y língula. Pequeños nódulos calcificados de aspecto residual en ambos pulmones. No se observan nódulos pulmonares sospechosos. Se ha hecho evidente compromiso erosivo en las plataformas vertebrales del disco D4-D5 y en la cab eza de la cuarta costilla izquierda a nivel de la articulación costovertebral , asociado a aumento de partes blandas. Dichas alteraciones no estaban presentes en examen previo.

Impresión:
Hallazgos compatibles con espondilodiscitis D4-D5. Bandas atelectásicas inespecíficas bilaterales.